TC de tórax

Hallazgos:
Tráquea y bronquios permeables, de calibre conservado. Numerosos nódulos pulmonares bilaterales de distintos tamaños, compatibles con metástasis. Opacidad en vidrio esmerilado en el segmento apico posterior del lóbulo superior izquierdo y relleno alveolar periférico, asociado a algunas opacidades nodulares mal definidas peribronquiales. Bandas parenquimatosas bilaterales, de aspecto atelectásico - cicatricial. Derrame pleural derecho y neumotórax tabicado. El derrame es leve y el neumotórax forma lóculos que se ubican principalmente en la región anterior y apical. Mínima burbuja aérea en la superficie pleural izquierda. Condensación en el segmentos apical del lóbulo superior derecho, asociado a neumotórax y el derrame pleural. Cuerpo extraño pleural en la base del hemotórax derecho, lineal de 3.4 cm de longitud y otro de 10 mm Grandes vasos de trayecto y calibre conservado. Corazón de tamaño normal. Leve cantidad de líquido pericárdico. Linfonodos mediastínicos e hiliares aumentados de tamaño. Trayecto superficial en la pared torácica con gas en la región anterior, posiblemente relacionado con el drenaje pleural. Fractura costales derechas.

Impresión diagnóstica:
Metástasis pulmonares. Hidroneumotórax derecho tabicado. Cuerpo extraño en la base de la región pleural derecha. Condensación y vidrio esmerilado inespecífico en el lóbulo superior izquierdo que puede corresponder a un compromiso inflamatorio - infeccioso. Adenopatías mediastínicas e hiliares.